TC de tórax

Hallazgos:
Vía aérea principal permeable. Leve engrosamiento de paredes bronquiales. No se observa focos de condensación. No han aparecido nódulos sospechosos. Superficies pleurales sin alteraciones. Leve derrame pericárdico. Corazón de tamaño normal. Escasa representación de las venas yugular interna y braquiocefálica izquierdas, con desarrollo de circulación colateral venosa mediastínica y en la pared torácica, como signo de trombosis crónica, previamente descrita. Resto de los vasos mediastínicos permeables y de calibre conservado. Ateromatosis calcificada aórtica, en arteria subclavia izquierda y arterias coronarias. No se observa adenopatías mediastínicas. Esqueleto torácico sin lesiones óseas traumáticas ni destructivas.

Impresión:
Examen sin evidencias de diseminación secundaria de primario conocido. Leve derrame pericárdico. Resto sin cambios significativos.